Informe de TC de tórax
Descripción de hallazgos: Adecuada opacificación del tronco de la arteria pulmonar. Esta es de calibre normal y se observa permeable, al igual que sus ramas principales y segmentarias. Ya no es visible el trombo subsegmentario posterior del lóbulo superior derecho. Corazón de tamaño normal. Relación VD/VI menor a uno. Aorta y ramas principales permeables, de calibre normal, al igual que la vena cava superior. No se observan adenopatías mediastínicas. Arbol traqueobronquial permeable. Persiste la atelectasia basal izquierda y ha aumentado levemente la derecha. Ha aumentado el derrame pleural bilateral, que ahora es de moderada cuantía. Enfisema centrolobulillar leve de predominio en lóbulos superiores y pequeña bula apical derecha, sin cambios. No se observan focos de condensación ni nódulos pulmonares. Signos de gastrectomía esófago-yeyuno-anastomosis. Ascitis perihepática de leve mayor cuantía.
Impresión: Aumento de los derrames pleurales bilaterales, que ahora son de moderada cuantía, asociados a atelectasias bibasales, de leve mayor cuantía a derecha. Leve enfisema. Leve aumento de la ascitis.